DESCRIPCIÓN DE HALLAZGOS: Tráquea y bronquios centrales permeables, pequeñas densidades adosadas al lumen de la tráquea, que se movilizan con tos, por lo que corresponden a secreciones. Moderado enfisema pulmonar. Opacidad en banda del tercio medio a derecha, compatible con una atelectasia o cicatriz. Respecto del examen previo persisten nódulos pulmonares, todos inferiores a 4 mm, sin variación. No hay nuevos nódulos. En particular, no observo opacidades espiculadas. Aorta torácica presenta dilatación de la porción sinusal hasta 4 cm, tiene morfología sugerente de válvula bicúspide. Arteria pulmonar de calibre normal. Linfonodos calcificados subcarinales. Corazón de tamaño conservado.
IMPRESIÓN: Moderado enfisema. Nódulos pulmonares, estables. Sospecha de válvula aórtica bicúspide con dilatación de la porción sinusal. Linfonodos mediastínicos calcificados, compatibles con enfermedad granulomatosa antigua.